INFORME DE TC DE TÓRAX

HALLAZGOS:
Traquea y bronquios principales permeables y de calibre normal. Arteria pulmonar y ramas segmentarias permeables y de calibre normal sin signos de TEP Aorta permeable y de calibre normal. Corazón de tamaño normal sin derrame pericardico. Campos pulmonares moderadamente expandidos con con foco de condensación basal izquierdo sin cambios respecto a examen previo y banda atelectásica en segmento superior del inferior derecho. No se observa derrame pleural